Informe de TC de tórax

Hallazgos:
Vía área principal permeable. No se observa imágenes de condensación. Pequeñas densidades centrolobulillares agrupadas principalmente en el lóbulo inferior izquierdo y en menor cantidad en língula, que no estaban presentes en examen previo. Opacidades lineales de aspecto atelectasico basales izquierda. Persisten nódulos pulmonares bilaterales menores de 4 mm. Nódulo calcificado de 4 mm en el segmento anterior del lóbulo inferior derecho. No se observa derrame pleural ni neumotórax. Aorta y tronco de la arteria pulmonar permeables y de calibre normal. Cámaras cardíacas de tamaño normal. No se observa linfonodos mediastínicos ni hiliares mayores de 10 mm.

Impresión:
Densidades centrolobulillares de reciente aparición en lóbulo inferior izquierdo y língula, posiblemente en relación a cuadro inflamatorio/infeccioso. Pequeños nódulos pulmonares bilaterales de naturaleza indeterminada.